Descripción de hallazgos:
Árbol traqueo-bronquial principal permeable. Múltiples focos de vidrio esmerilado en todos los lóbulos, de predominio periférico y mayor a derecha, algunos de ellos asociados a pequeños focos de condensación. Escaso enfisema centroacinar mayor a derecha. Quiste aislado en el segmento basal lateral del lóbulo inferior derecho de 10 mm. No se identifican ni nódulos sospechosos. Superficies pleurales y pericardio sin alteraciones. Corazón de tamaño normal. Grandes vasos mediastínicos de trayecto y calibre normales. Adenopatía paratraqueal superior derecha de 12 mm. Esqueleto torácico sin lesiones de aspecto agresivo. En los cortes visibles del abdomen, se identifica nefrolitiasis izquierda, no obstructiva y divertículos de colon sin signos de complicación.

Impresión:
Compromiso parenquimatoso pulmonar bilateral multifocal altamente sugerente de neumopatía COVID 19. Enfisema pulmonar. Adenopatía mediastínica, inespecífica. Nefrolitiasis izquierda, no obstructiva. Divertículos de colon sin signos complicación.